Tomografía computada de tórax

Descripción de hallazgos:
Examen limitado por ausencia de uso de medio de contraste Árbol tráqueo-bronquial principal permeable. Pulmones sin imágenes de condensación. Opacidad nodular en vidrio esmerilado en el segmento basal posterior del lóbulo inferior izquierdo que mide 19 mm. Patrón de atenuación en mosaico de pefusión con disminución de la representación de las estructuras vasculares en las zonas hipodensas,. Atelectasias subsegmentarias en el lóbulo inferior derecho y en la língula. No se observa derrame pleural. No se observa linfonodos mediastínicos aumentados de tamaño. Corazón de tamaño en el límite superior de la normalidad. Calcificaciones en arterias coronarias. Tronco de la arteria pulmonar aumentado de calibre, mide 38 mm. Resto de grandes vasos mediastínicos de trayecto y calibre normales.

Impresión:
Nódulo en vidrio esmerilado del lóbulo inferior izquierdo de naturaleza indeterminada. Se sugiere controlar en 3 meses. Ateromatosis aortocoronaria. Arteria pulmonar aumentada de calibre asociado a la presencia de patrón de mosaico de perfusión, hallazgos que podrían estar en el contexto de un TEP crónico, no caracterizable en este estudio no contrastado. Se sugiere correlacionar con antecedentes clínicos y de laboratorio.